Informe de TC de tórax
Descripción de hallazgos: Vía aérea principal permeable. Tubo traqueal en posición baja, a 15 mm de la carina. Se ha resuelto el extenso compromiso condensante pulmonar bilateral pero han aparecido múltiples nódulos pulmonares bilaterales de distribución aleatoria y de distintos tamaños, los mayores en región apical del lóbulo superior izquierdo. Algunos nódulos en el lóbulo medio y lóbulo superior derecho están cavitados. No se observa neumotórax. Derrame pleural derecho moderado no loculado con densidad de agua. Derrame pleural laminar izquierdo. Grandes vasos mediastínicos permeables y de calibre normal. Corazón tamaño normal. Leve derrame pericárdico. Linfonodos cervicales inferiores, mediastínicos e hiliares bilaterales aumentados de tamaño de hasta 26 mm, similares a examen previo. Sonda enteral avanzada a estómago. Catéter yugular derecho con extremo distal en la unión cavo atrial y catéter central de inserción periférica izquierdo con extremo en la aurícula derecha. Sin lesiones óseas de carácter agresivo.
Impresión: Nódulos pulmonares bilaterales, que pueden ser de origen infeccioso, no es posible descartar etiología fúngica. Derrame pleural derecho moderado e izquierdo leve. Adenopatías cervicales inferiores, mediastínicas e hiliares bilaterales. Leve derrame pericárdico.